Informe de TC de tórax
Hallazgos: Árbol tráqueo-bronquial principal permeable. Grandes vasos mediastínicos de trayecto y calibre normal. Pulmones bien insuflados, sin sombras de condensación. Nódulo de 5 mm en el segmento basal posterior del lóbulo inferior izquierdo. Nódulo de 3 mm en el segmento superior del lobulo inferior izquierdo. Nódulo de 2 mm en el segmento basal lateral del lóbulo inferior izquierdo. No se observa derrame pleural. No se observa linfonodos mediastínicos aumentados de tamaño. Corazón de tamaño normal.
Impresión: Nódulos pulmonares de naturaleza indeterminada sin variaciones respecto a exámen de Diciembre 2010.